Tomografía computada de tórax
Antecedentes clínicos: Isquemia de mano izquierda. Obs embolia.
Descripción de hallazgos: Artefactos de movimiento que limitan parcialmente la evaluación. La raíz aórtica no es evaluable. Aorta torácica de trayecto y calibre conservado. Placas de ateroma en el cayado aórtico y aorta descendente, algunas de ellas de hasta 4 mm y de contornos regulares. No se observan lesiones ulceradas. Troncos supraaórticos de calibre conservado. Placa de ateroma cálcica en el origen de la arteria subclavia izquierda. Arteria pulmonar de calibre conservado. Corazón de tamaño normal. No se observan imágenes sugerentes de trombos intracavitarios. Calcificaciones en el anillo la válvula mitral. Válvula mitral y aórtica parcialmente evaluables. Tráquea y bronquios permeables. Engrosamiento bronquial basal bilateral Focos de aumento atenuación en vidrio esmerilado parcheado y leve condensación bilateral, de distribución predominantemente periféricas. Nódulo de 7 mm en el lóbulo superior derecho de contornos bien delimitados. No se observan focos de condensación.No se observa derrame pleural. Adenopatía periesofágica aislada de 14 mm bajo la carina. Linfonodos cervicales inferiores y axilares normales. Estructura ósea sin lesiones destructivas o infiltrativas.
Impresión diagnóstica: Aterosclerosis aórtica sin signos de complicación. Focos de vidrio esmerilado y leve condensación basal bilateral inespecíficos, posiblemente de origen inflamatorio.